INFORME DE TC DE TÓRAX

HALLAZGOS:
Árbol traqueo bronquial principal permeable. Pulmones adecuadamente insuflados. No se observan focos de condensación. Nódulo sólido subpleural de 3 mm en el segmento superior del lóbulo inferior derecho (imagen 92). Nódulos sólido subpleural de 4 mm en el segmento basal antero - medial del lóbulo inferior izquierdo (imagen 133). Superficies pleurales sin alteraciones. Corazón de tamaño normal. Pericardio sin alteraciones. Adenopatias en grupos preaórtico, aortopulmonar, paratraqueales inferiores bilaterales, subcarinales y periesofágicos de hasta 26 mm. Esqueleto torácico sin lesiones destructivas.

IMPRESIÓN DIAGNÓSTICA:
Múltiples adenopatías mediastínicas compatibles con implantes secundarios de su patología de base. Diminutos nódulos pulmonares bilaterales de naturaleza indeterminada.